Descripción de hallazgos:
Corazón y vasos mediastino de calibre y trayecto normal, no se demostró adenopatías mediastínicas. Pericardio fino y sin derrame. Múltiples placas pleurales parcialmente calcificadas, en ambos hemitórax. Al comparar con tomografía previa (año 2012) no hay variaciones significativas en cuanto a la alteración pleural descrita. Pulmones adecuadamente insuflados, no se demostró nódulos o masas sospechosos. Opacidades mal delimitadas hacia el lóbulo inferior izquierdo, sugerentes de bronquiolitis.

Impresión:
Placas pleurales calcificadas, compatibles con enfermedad pleural por exposición al asbesto, que permanecen estables. Focos de bronquiolitis en relación a lóbulo inferior izquierdo.